HALLAZGOS: Árbol traqueo bronquial principal permeable. Ha desaparecido el nódulo del LSI. Patrón de atenuación en mosaico en el LSD con áreas de menor densidad asociadas a signos de enfermedad de la vía aérea (engrosamiento parietal bronquial, bronquiectasias cilíndricas y densidades centrolobulillares). Superficies pleurales y pericardio sin lesiones. Corazón de tamaño normal Grandes vasos mediastínicos de trayecto y calibre normal. Calcificaciones en el plano de la válvula aórtica y en arterias coronarias. Placas de ateroma de superficie irregular en el arco aórtico, aorta descendente y en vasos supraaórticos, con ulceraciones a nivel del arco y aorta descendente, sin cambios significativos respecto estudio previo Linfonodos mediastínicos de tamaño normal. No se observan lesiones traumáticas ni infiltrativas en el esqueleto torácico. Espondilosis en columna dorsal. Hemangiomas de los cuerpos vertebrales T6, T10 y T11, sin variaciones. Reservorio de quimioterapia en tejido celular subcutáneo de la región pectoral derecha con extremo distal de catéter ubicado en vena cava superior.
IMPRESIÓN: Examen sin signos de diseminación torácica. Ateromatosis aortocoronaria y de troncos supraaórticos, con ulceración a nivel del arco y aorta descendente, sin cambios. Signos de bronquiolitis constrictiva en el LSD.